Informe de TC de tórax

Hallazgos:
Árbol traqueo-bronquial principal permeable. Nodulo de 21 mm, de bordes lobulados y espiculados en el segmento basal medial del LID. Linfonodo hiliar derecho de 6 mm. Linfonodo subcarinal de 7 mm en el eje menor. Linfonodo paratraqueal inferior derecho de 13 mm en el eje menor. Linfonodo paratraqueal superior derecho de 6 mm en el eje menor Linfonodo para aortico de 6 mm en el eje menor. Pequeñas placas de engrosamientos pleural a izquierda a nivel de la carina. Corazón de tamaño normal. Pericardio sin alteraciones Grandes vasos mediastínicos de trayecto y calibre normales. Lesión focal predominantemente lítica y con reacción perióstica en sexto arco costal derecho de aspecto agresivo.

Impresión diagnóstica:
Nódulo pulmonar de aspecto neoplásico. Linfonodo hiliar, subcarinal y paratraqueales derecho, el paratraqueal inferior aumentado de tamaño. Lesión focal de la sexta costilla derecha, sospechosa de implante secundario.